Hallazgos:
Examen técnicamente adecuado, con buena opacificación de la arteria pulmonar y sus ramas. No se observan defectos de llene en el árbol arterial pulmonar compatibles con trombos. Tronco de la arteria pulmonar de 25 mm de diámetro. Cámaras cardiacas de tamaño conservado, con relación VD/VI < 1. Grandes vasos mediastínicos sin alteraciones. No se observan linfonodos mediastínicos aumentados de tamaño. Derrame pleural laminar derecho, Pericardio sin alteraciones. Abundantes secreciones en el bronquio para el LID. Resto de árbol traqueo-bronquial principal permeable. Atelectasia parcial del LID, con algunos focos de relleno alveolar en segmentos basales posteriores. Atelectasias subsegmentarias basales izquierdas. Esqueleto torácico sin lesiones traumáticas ni infiltrativas evidentes. Sonda enteral con extremo distal en el cuerpo gástrico.

Impresión diagnóstica:
Examen sin evidencias de tromboembolismo pulmonar. Atelectasia casi completa del LID asociado a focos de relleno alveolar, posiblemente de origen inflamatorio - infeccioso. Derrame pleural laminar a derecha.